Tomografía computada de tórax
Hallazgos: Persisten los cambios postquirúrgicos de interposición enteral mediastínica anterior retroesternal y faringo-entero anastomosis en la región cervical lateral izquierda. En el presente examen, ya no son evidentes las colecciones retrotraqueales descritas en el examen previo. Han aparecido un foco de condensación atelectásico en el segmento basal posterior del LID y múltiples focos nodulares en vidrio esmerilado de distribución peribronquial en el lóbulo inferior derecho y en el segmento posterior del lóbulo superior derecho. Completa regresión del derrame pleural bilateral. Vía aérea principal permeable. Corchete metálico en cavidad pleural derecha Grandes vasos mediastínicos permeables y de calibre conservado. Corazón de tamaño normal. No se observa derrame pericárdico. No se identifica adenopatías hiliares o mediastínicas. Esqueleto sin lesiones.
Impresión: Aparición de múltiples focos de bronquiolitis en el pulmón derecho y una condensación basal posterior ipsilateral, de probable etiología infecciosa. Regresión completa de la colección mediastínica superior retrotraqueal y del derrame pleural bilateral.